Informe de TC de tórax
Descripción de hallazgos: Vía aérea principal permeable. Engrosamiento difuso de las paredes bronquiales. No se observa focos de condensación. Opacidades en vidrio esmerilado peribroncovasculares en los lóbulos inferiores, mayor a izquierda y en el lóbulo superior izquierdo. No se observan signos de enfermedad intersticial. Mínimo enfisema pulmonar paraseptal. No se identifica nódulos pulmonares sospechosos. Superficie pleural lisa, sin derrame. Grandes vasos mediastínicos de calibre normal. Escasas calcificaciones parietales en la aorta descendente. Corazón de tamaño normal, sin derrame pericárdico. Calcificaciones en arterias coronarias. Marcapasos en hemitórax anterior izquierdo, con extremos de electrodos en orejuela derecha y VD. No se observa adenopatías mediastínicas o hiliares. Esqueleto torácico sin lesiones de tipo agresivo.
Impresión diagnóstica: Focos de vidrio esmerilado en lóbulos inferiores y lóbulo superior izquierdo, posiblemente de origen inflamatorio. Ateromatosis aortocoronaria. Mínimo enfisema pulmonar.